HALLAZGOS:
Vía aérea central permeable. Estructuras vasculares mediastínicas de trayecto y calibre normales. Linfonodos mediastínicos aumentados de tamaño, paratraqueales inferiores derechos y subcarinales, de aproximadamente 15 mm de diámetro. Adenopatías hiliares derechas cuyos diámetros no es posible medir con precisión por ausencia de medio contraste. No se observan foco de condensación pulmonar. Nódulo sólido de 5 mm de diámetro en el lóbulo inferior izquierdo (imagen 96). Nódulo sólido de 4 m de diámetro en el segmento apicoposterior de lóbulo superior izquierdo (imagen 20). Para nódulo sólido de 3 mm de diámetro en segmento lateral del lóbulo medio (imagen 94). Pequeños nódulos pulmonares poligonales y adosados a la pleura con aspecto de linfonodos intrapulmonares.

IMPRESIÓN:
Adenopatías mediastínicas e hiliares derechas. Pequeños nódulos pulmonares de naturaleza indeterminada.